INFORME DE TC DE TÓRAX

ANTECEDENTES CLÍNICOS:
Síndrome febril. Condensación del lóbulo superior izquierdo.

HALLAZGOS:
Tráquea y bronquios permeables. Foco de condensación y vidrio esmerilado en el lóbulo superior izquierda que compromete el segmento apicoposterior y língula. La condensación se ha extiendido al segmento superior del lóbulo inferior izquierdo y parte de los segmentos basales. No se observan signos sugerentes de necrosis. Disminución de volumen y banda atelectásica gruesas en el segmento basal posterior izquierdo y atelectasia en los segmentos basales en relación a una ascenso del diafragma a derecha. No se observan nódulos sospechosos. Derrame pleural izquierdo marginal. Aorta torácica y arteria pulmonar de calibre conservado. Corazón de tamaño normal. No se observan adenopatías mediastínicas. Adenopatías hiliares izquierdas. Linfonodos cervicales inferiores y axilares normales. Estructura ósea sin lesiones destructivas o infiltrativas.

IMPRESIÓN DIAGNÓSTICA:
Condensación en el lóbulo superior e inferior izquierdo. Atelectasias basales bilaterales. Mínimo derrame pleural izquierdo.